HALLAZGOS: Grandes vasos mediastínicos de trayecto y calibre normal. Troncos supraorticos permeables y sin alteraciones parietales ni evidencia de disección. Pulmones bien insuflados, sin imágenes de condensación ni nódulos. No se observa derrame pleural. No se observa linfonodos mediastínicos aumentados de tamaño. Corazón de tamaño normal.
IMPRESIÓN: Examen sin hallazgos patológicos.